Tomografía computada de tórax

Descripción de hallazgos:
Árbol traqueo-bronquial principal permeable. No se observa imágenes de condensación. Pequeño nódulo de 3 mm calcificado en segmento basal lateral derecho (imagen n° 177) Se ha resecado el nódulo del segmento lateral del lóbulo medio, actualmente se visualizan bandas cicatriciales y elementos de sutura a este nivel. Pleura normal. Corazón de tamaño normal con algunas calcificaciones coronarias. Pericardio sin alteraciones. Grandes vasos mediastínicos de calibre y trayecto conservado. Aorta elongada con tenues calcificaciones del arco aórtico. No se observa adenopatías mediastínicas, hiliares ni axilares. Esqueleto torácico sin lesiones traumáticas ni infiltrativas evidentes. Espondilosis dorsal.

Impresión:
Leve ateromatosis aortocoronaria.